INFORME DE TC DE TÓRAX

HALLAZGOS:
Tráquea y bronquios permeables, con mayor diámetro anteroposterior traqueal. Engrosamiento bronquial difuso. Nódulo sólido de bordes irregulares y espiculados de 13 mm en segmento posterior de lóbulo superior derecho. No se observan imágenes de condensación. Atelectasia subsegmentarias lingular y de los segmentos posteriores de ambos lóbulos inferiores. Moderado derrame pleural bilateral, algo mayor a izquierda. Leve engrosamiento septal liso en ambas bases. Enfisema pulmonar centrolobulillar confluente y paraseptal bilateral, de predominio en lóbulos superiores. Corazón aumentado de tamaño, con dilatación auricular izquierda. Escaso líquido pericárdico. Calcificación en plano valvular aórtico y extensas calcificaciones en arterias coronarias. Tronco de la arteria pulmonar de calibre normal, con leve prominencia de las ramas principales. Aorta de calibre normal, con múltiples y extensas placas de ateroma cálcicas parietales. También se identifican extensas placas cálcicas en troncos supraaórticos. No se identifican adenopatías mediastínicas ni axilares. Esqueleto torácico sin lesiones infiltrativas ni destructivas evidentes. Cambios degenerativos en columna dorsal. Aumento de tamaño glandular mamario bilateral y simétrico. Cálculo calcificado en la vesícula biliar de 8 mm. Imágenes hipodensas hepáticas bilaterales que pueden corresponder a quistes en este estudio no contrastado.

IMPRESIÓN:
Nódulo pulmonar de aspecto sospechoso en el lóbulo superior derecho. Moderado enfisema pulmonar. Cardiomegalia. Moderado derrame pleural bilateral y leve pericárdico. Leve engrosamiento septal que puede traducir congestión pulmonar. Ateromatosis aortocoronaria y de vasos supraaórticos. Colecistolitiasis.